Informe de TC de tórax
Hallazgos: Tráquea y bronquios principales permeables. Engrosamiento parietal bronquial difuso, inespecífico. No se identifican focos de condensación. Nódulo sólido de 8 mm en el segmento basal lateral del lóbulo inferior derecho (imagen 166). Nódulo sólido de 7 mm localizado en el segmento superior del lóbulo inferior derecho (imagen 145). Nódulo sólido subpleural de 6 mm en el segmento lingular inferior del lóbulo superior izquierdo. (Imagen 216). Otros nódulos sólidos menores a 6 mm. Uno pericisural izquierdo (Imagen 150) y otro del lóbulo superior izquierdo (Imagen 151). La mayoría de los nodulos descritos con caracteristicas morfologicas y de ubicación sugerentes de linfonodos intrapulmonares. Mínima cantidad de enfisema centrolobulillar, de predominio basal. Leve fibrosis cortical periosteofitos en el segmento basal medial del LID. No se observa derrame pleural ni pericárdico. Corazón de tamaño normal. Grandes vasos mediastínicos de calibre conservado. No se identifican linfonodos mediastínicos, hiliares ni axilares aumentados de tamaño. No se observan lesiones óseas traumáticas ni infiltrativas.
Impresión: Nódulos sólidos pulmonares bilaterales de hasta 8 mm, la mayoria con características sugerentes de linfonodos intrapulmonares.. Enfisema pulmonar. Discreto engrosamiento parietal bronquial, probablemente asociado a habito tabáquico.